HALLAZGOS:
Se cuenta con examen previo del 18 de junio de 2010 para comparar. La masa pulmonar del segmento basal medial del lóbulo inferior derecho ha disminuido de tamaño con respecto al examen previo, midiendo actualmente 51 x 30 x 43 mm (antes medía 59 mm de diámetro máximo), que se encuentra en íntimo contacto con la pleura parietal, sin clara evidencia de infiltración mediastínica. No se identifican otros nódulos ni masas pulmonares. No se observa derrame pleural ni neumotórax. Corazón de tamaño normal. Aorta de trayecto y calibre habitual. No se identifican adenopatías mediastínicas. Árbol traqueo bronquial principal permeable.

IMPRESIÓN:
Masa pulmonar del lóbulo inferior derecho, de menor tamaño que en examen previo.